Tomografía computada de tórax
Descripción de hallazgos: Tráquea y bronquios principales permeables. No se observan focos de condensación. No han aparecido nódulos pulmonares sospechosos. Superficies pleurales sin alteraciones. Corazón de tamaño normal. Pericardio fino. Grandes vasos mediastínicos de trayecto y calibre normal. No se observan linfonodos aumentados de tamaño. Linfonodo axilar izquierdo calcificado. Esqueleto torácico sin lesiones traumáticas ni destructivas. Malformación vascular del cuerpo vertebral T11. Aumento del tejido mamario bilateral.
Impresión: Estudio sin evidencia de diseminación torácica.